TOMOGRAFÍA COMPUTADA DE TÓRAX
HALLAZGOS: Vía aérea principal permeable. El derrame pleural derecho actualmente es de severa cuantía, presenta contornos convexos en el lóbulo superior y realce de las hojas pleurales. No se observa derrame pleural izquierdo. El derrame determina atelectasia completa del lóbulo inferior derecho, del lóbulo medio y del segmento posterior del lóbulo superior derecho. No se observa imágenes sugerentes de abscesos en el parénquima pulmonar. Atelectasias subsegmentarias en el lóbulo inferior izquierdo. Grandes vasos del mediastino permeables. Corazón de tamaño normal. No se observa derrame pericárdico. Linfonodos mediastínicos paratraqueales superiores e inferiores, subcarinales e hiliares derechos de hasta 10 mm. Esqueleto torácico sin lesiones destructivas.
IMPRESIÓN DIAGNÓSTICA: Derrame pleural derecho severo complicado.